Tomografía computada de tórax

Hallazgos:
Vena cava superior e inferior, ambos troncos venosos al igual que las venas subclavias y yugulares internas son permeables y no presentan estenosis ni trombos, tampoco se demostró compresión extrínseca. Dilatación de vena yugular interna derecha distal, pre confluencia con la vena subclavia ipsilateral, de 24 mm. Prominencia de vena yugular externa derecha y sus ramas superficiales. Aorta torácica de trayecto y calibre conservado en todos sus segmentos. Las medidas de la raíz aórtica son: Anillo valvular aórtico: 21 mm. Porción sinusal: 29 mm. Unión sinotubular: 22 mm. Aorta ascendente proximal: 23 mm. No se identifica flap de disección, hematomas intramurales ni dilataciones aneurismáticas arteriales. Tronco supraaórticos de calibre y trayecto conservados. El tronco de la arteria pulmonar mide 25 mm. Corazón de tamaño normal. Pericardio sin alteraciones. No se identifican linfonodos mediastínicos aumentados de tamaño. Árbol traqueo bronquial principal permeable. Pulmones adecuadamente insuflados. No se observan focos de condensación. Nodulo de 5 mm bsal izquierdo (img 118) Superficies pleurales sin alteraciones. Esqueleto torácico sin lesiones.

Impresión:
Dilataciones de la vena yugular interna, externa y sus ramas a derecha, sin evidencia de obstrucción o trombosis venosa actual. Pequeño nódulo pulmonar indeterminado, se sugiere controlar con TC no contrastada en un año.